HALLAZGOS: Adecuada opacificación del tronco de la arteria pulmonar, sus ramas principales, lobares y segmentarias, sin identificarse defectos de llenado sugerentes de troboembolismo pulmonar. Tronco de la arteria pulmonar de calibre aumentada hasta 3.2 cms. Aumento de tamaño del VD con relación VD/VI de 1. Engrosamiento de la pared libre del VD. Árbol tráqueo-bronquial principal permeable. Parénquima pulmonar sin alteraciones. No se evidencia derrame pleural ni neumotórax.
IMPRESIÓN: Examen sin signos de TEP Dilatación del tronco de la arteria pulmonar y signos de leve sobrecarga de las cámaras cardiacas derechas